INFORME DE TC DE TÓRAX

HALLAZGOS:
Árbol tráqueo bronquial permeable. Pulmones adecuadamente insuflados. Sin imágenes de condensación ni nódulos sospechosos. Enfisema centrolobulillar y paraseptal leve principalmente en lóbulos superiores. Opacidades reticulares con retículo intralobulillar en segmento posterior de ambos pulmones, de preferencia a derecha. Superficies pleurales y pericardio sin alteraciones. Grandes vasos mediastínicos de trayecto normal. Placas de ateroma parcialmente calcificadas en aorta y subclavia izquierda. No se observa linfonodos mediastínicos aumentados de tamaño. Región abdominal evaluable, sin lesiones evidentes. Espondilosis dorsal.

IMPRESIÓN:
No se observan nódulos sospechosos en este estudio. Enfisema pulmonar. Ateromatosis aórtica.